Tomografía computada de tórax
Hallazgos: Árbol traqueo-bronquial principal permeable. No observo focos de condensación ni nódulos pulmonares de aspecto sospechoso. Dos pequeñas opacidades nodulares poligonales pericisurales en lóbulo medio y en lóbulo inferior izquierdo de 3 mm, con aspecto de linfonodos intrapulmonares, sin cambios respecto a estudio previo. Superficies pleurales y pericardio sin alteraciones. Grandes vasos mediastínicos calibre y trayecto normal. Aorta con fina placas de ateroma calcificadas. Corazón de tamaño normal. No observo linfonodos mediastínicos aumentado de tamaño. Colecistectomía y dilatación de vía biliar extrahepática, que mide hasta 11mm en el colédoco, sin factor obstructivo evidente. Vía biliar intrahepática de calibre normal.
Impresión diagnóstica: Estudio torácico sin hallazgos patológicos. Leve dilatación de vía biliar extrahepática sin factor obstructivo evidente. Considerar en contexto de colecistectomía.